Informe de TC de tórax

Antecedentes:
Úlcera aorta descendente. IAM 2013 con stent.

Hallazgos:
Aorta torácica de calibre y trayecto conservados en todos sus segmentos. Placas cálcicas aisladas en arco y aorta descendente. Placa de aspecto ulcerado de 17 mm de longitud ubicada en el aspecto posterolateral de la aorta descendente a la altura del cuerpo vertebral de T7, sin signos de complicación ni dilatación a este nivel. Medidas de la aorta: Segmento Medida (mm) Anillo valvular aórtico 24 Porción sinusal 30 Unión sino-tubular 25 Aorta ascendente proximal 30 Aorta ascendente distal 28 Arco aórtico transverso 24 Arco aórtico distal 24 Istmo 18 Aorta descendente 26 Tronco de la arteria pulmonar de 27 mm de diámetro. Corazón de tamaño normal. Stent en segmento proximal de arteria coronaria derecha. Linfonodos mediastínicos de tamaño normal. Superficies pleurales y pericardio sin alteraciones. Árbol traqueo-bronquial principal permeable. Pulmones adecuadamente insuflados, sin imágenes de condensación ni nódulos. Esqueleto torácico sin lesiones.

Impresión diagnóstica:
Placa aterosclerótica ulcerada en aorta descendente.